TOMOGRAFÍA COMPUTADA DE TÓRAX
DESCRIPCIÓN DE HALLAZGOS: Aorta permeable, en todo su trayecto torácico, presenta como variante anatómica arteria vertebral izquierda desde el arco aórtico. Valvula aórtica tricuspide, con velos engrosados y con calcificaciones. Escasas placas calcificadas en las paredes del arco aortico y aorta descendente proximal. Las arterias coronarias nacen de sus senos correspondientes. Las medidas de los segmentos aórticos son: Anillo aórtico 28 mm Porción sinusal 41 mm Unión sino - tubular 32 mm Aorta ascendente proximal 37 mm Aorta ascendente distal 35 mm Arco aórtico transverso 29 mm Istmo 30 mm Aorta descendente a la altura del bronquio fuente izquierdo 29 mm Aorta a nivel del hiato Aórtico 21 mm El tronco de la arteria pulmonar mide 26 mm. Corazón de tamaño aumentado, a expensas de las cavidades cardíacas izquierdas. Calcificaciones en territorio de arterias coronarias. No se observan linfonodos aumentados de tamaño. Árbol traqueo bronquial principal permeable. No se identifican focos de condensación ni nódulos mayores a 4 mm en este estudio. Esqueleto torácico sin lesiones óseas destructivas.
IMPRESIÓN: Dilatación de la porción sinusal de la raíz aórtica. Ateromatosis calcica aórtica y coronaria. Calcificación de velos aórticos.